TC de tórax

Hallazgos:
Árbol traqueo bronquial principal permeable. Pequeño divertículo traqueal posterolateral derecho. Leve dilatación bronquiolar de los lóbulos superiores. Pulmones sin imágenes de condensación. Atelectasias subsegmentarias basales. Pequeños nódulos pulmonares menores de 5 mm periféricos en los lóbulos superiores, algo mayores a derecha, inespecíficos. Enfisema paraseptal leve. No se observa derrame pleural. Superficie pleural y pericardio sin lesiones. Corazón de tamaño normal. Calcificaciones coronarias. Grandes vasos mediastínicos de trayecto y calibre conservado. Placas hipodensas con algunas calcificaciones en arco aórtico y aorta descendente. Linfonodos mediastínicos de tamaño normal. No se observa lesiones infiltrativas en esqueleto torácico. Hernia hiatal por deslizamiento. Pequeñas lesiones hepáticas hipodensas bilaterales, que pueden corresponder a quistes.

Impresión diagnóstica:
Pequeños nódulos pulmonares bilaterales, inespecíficos. Ateromatosis aortocoronaria. Hernia hiatal.